Descripción de hallazgos: Derrame pleural bilateral, de mayor cuantía al comparar con estudio previo disponible. Aorta y arteria pulmonar de calibre normal. Corazón de tamaño conservado. Derrame del plano pericárdico, de carácter moderado, diminutas burbujas retroesternales y leve enfisema de partes blandas de región supraclavicular derecha. Pequeñas burbujas de gas en región paraesofágica derecha alta por encima del arco aórtico. Parénquima pulmonar muestra atelectasia pasiva de la porción dependiente de ambos lóbulos inferiores, no observando imágenes de condensación. Árbol traqueo bronquial principal permeable. Cerclaje de alambre esternal. Los cortes que incluyen abdomen muestran moderada ascitis, de similar cuantía a aquella presente en estudio previo disponible.